Tomografía computada de tórax

Descripción de hallazgos:
Árbol traqueo-bronquial principal permeable. La masa del lóbulo medio ha disminuido levemente de tamaño, en este control mide 42 x 25 mm versus 43 x 27 mm en los mismos ejes en el examen previo. La masa del segmento basal medial del lóbulo inferior derecho también ha disminuido de tamaño, actualmente mide 16 x 29 mm (en examen previo 42 mm). Persiste leve enfisema pulmonar de predominio centrolobulillar. Ha aparecido vidrio esmerilado periférico bibasal asociado a leve engrosamiento septal interlobulillar, sin bronquiolectasias por tracción ni panal. No se observa derrame pleural. Corazón de tamaño normal. Pericardio sin alteraciones. Grandes vasos mediastínicos de trayecto y calibre normales. Placas de ateroma predominantemente no calcificadas parietales aórticas. Adenopatías hiliar derecha de 11 mm y subcarinal de 12 mm. Adenopatías axilares izquierdas con realce periférico y centro hipodenso de hasta 10 mm, con leve aumento de densidad del tejido adiposo circundante. Se observa dilatación esofágica, con presencia de contenido en el lumen Lesión osteolítica de aspecto agresivo en el sexto arco costal anterior izquierdo, fracturada, no desplazada, con leve aumento de volumen de las partes blandas adyacentes.

Impresión diagnóstica:
Control de cáncer pulmonar, con disminución de tamaño de las masas del lóbulo medio y del lóbulo inferior derecho. Adenopatías hiliar derecha, subcarinal y axilares izquierdas. Aparición de lesión osteolítica de aspecto agresivo costal izquierda. Signos de enfermedad pulmonar intersticial bibasal sin fibrosis, pudiera corresponder a toxicidad por drogas. Leve enfisema pulmonar. Ateromatosis aórtica.